TC DE TÓRAX

HALLAZGOS:
Árbol traqueo-bronquial principal permeable. Bronquiectasias cilíndricas y algunas saculares bilaterales. Lesiones condensantes hacia los ápices pulmonares, mayor a derecha, con algunas cavitaciones. Nódulos centrolobulillares en el segmento lateral del lóbulo medio, con morfología en "árbol en brotes", asociado a bronquiectasia bronquielectasias y engrosamiento de las paredes bronquiales. Engrosamientos pleurales focales bilaterales, mayor a derecha y de predominio hacia el lóbulo superiores. Opacidades reticulares subpleurales bibasales, sugerente de hipoinsuflación pulmonar. No se observa derrame pleural ni neumotórax. Corazón de tamaño normal. No se observa derrame pericárdico. . Grandes vasos mediastínicos de trayecto y calibre conservados. Extensa ateromatosis mixta parcialmente calcificada aortica. No se observan linfonodos mediastínicos aumentados de tamaño. Esqueleto torácico sin evidencias de lesiones traumáticas ni destructivas.

IMPRESIÓN DIAGNÓSTICA:
Lesiones condensantes hacia los ápices pulmonares con algunas cavitaciones y nódulos centrolobulillares con morfología en "árbol en brotes", hacia el segmento lateral del lóbulo medio, sugerente de tuberculosis. Correlacionar con antecedentes clínicos. Engrosamientos pleurales focales bilaterales. Ateromatosis cálcica aórtica y de los vasos supraaórticos.